Hallazgos: Tronco de la arteria pulmonar adecuadamente contrastado y permeable, mide aprox. 28 mm. No se observan defectos de llene sugerentes de trombos en sus ramas principales ni segmentarias. Corazón aumentado de tamaño. No se observan trombos intracavitarios. Atelectasia cicatricial del lobulo superior derecho. Lesiones de aspecto cicatricial en el lobulo superior izquierdo y segmento superior del lobulo inferior derecho, asociado a bronquiectasias por tracción. Aumento de grosor de las paredes bronquiales. Patrón de atenuación en mosaico en ambos pulmones, con disminución del número y calibre de las estructuras vasculares en los segmentos de mayor transparencia. Nódulos pulmonares bilaterales calcificados y algunas imágenes tubulares con contenido cálcico sugerentes de mucoceles. Pequeños nódulos pulmonares izquierdos de hasta 4 mm. Grandes vasos mediastínicos de trayecto y calibre normal. Derrame pleural laminar bilateral. No se observa linfonodos mediastínicos aumentados de tamaño. Ateromatosis mixta de aorta y de arterias coronarias. Dilatación esofágica secundaria a tracción por atelectasia del lóbulo superior derecho.
Impresión diagnóstica: Examen negativo para TEP: Atelectasia cicatricial de ambos lóbulos superiores, mayor a derecha. Hallazgos compatibles con bronquiolitis constrictiva, posiblemente postinfecciosa. Ateromatosis aórtica y de arterias coronarias. Cardiomegalia.